TOMOGRAFÍA COMPUTADA DE TÓRAX

HALLAZGOS:
Tráquea y bronquios de calibre normal, permeables. Discreto engrosamiento septal bibasal. Nódulo de 3 mm sólido en segmento lateral del lóbulo medio. No se identifica imágenes de condensación. No hay evidencias de derrame pleural. Corazón aumentado de tamaño, con dilatación de las aurículas. Prótesis valvular aórtica y mitral. Calcificación en arterias coronarias. Aorta permeable y de calibre conservado, con placas de ateroma calcificadas en las paredes. Elongación de tronco braquiocefálico. Arteria pulmonar de 28 mm. Adenopatías paratraqueales superiores e inferiores derechas, subaórticas, prevertebral e hiliares derechas de hasta 12 mm. Cerclajes esternales continuos. No se identifica lesiones óseas destructivas.

IMPRESIÓN:
Pequeño nódulo pulmonar en lóbulo medio, de carácter inespecífico. Leve engrosamiento intersticial bibasal probablemente por fenómenos de congestión pulmonar. Adenopatías mediastínicas e hiliares derechas. Ateromatosis aortocoronaria. Dilatación biauricular.